Tomografía computada de tórax
Hallazgos: Tráquea permeable. Masa pulmonar ubicada en los segmentos apical y posterior del lóbulo superior derecho, heterogénea, con algunas áreas hipodensas. Contacta ampliamente la superficie pleural en la periferia y hacia medial engloba las estructuras broncovasculares del hilio . Se asocia a áreas circundantes en vidrio esmerilado y engrosamiento septal interlobulillar. Imagen focal en vidrio esmerilado de 2 cm de diámetro en el segmento basal lateral del lóbulo inferior izquierdo. Grandes vasos mediastínicos de calibre y trayecto conservado. . Aumento de tamaño de linfonodos paratraqueales superiores e inferiores izquierdos, subcarinales e hiliares izquierdos, de hasta 12 mm a nivel paratraqueal superior izquierdo. Ateromatosis aórtica mixta. Corazón de tamaño normal. No se observa derrame pericárdico. Ateromatosis coronaria. No se observa derrame pleural ni neumotórax. Cambios degenerativos de la columna dorsal.
Impresión: Masa pulmonar de aspecto neoplásico en el lóbulo superior derecho, Imagen focal en vidrio esmerilado en el segmento basal lateral del lóbulo inferior izquierdo, de aspecto inespecífico. Adenopatías mediastínicas,. Ateromatosis aórtica y coronaria.